TC DE TÓRAX
DESCRIPCIÓN DE HALLAZGOS: Tráquea y bronquios principales permeables. No se identifican imágenes de condensación. No se observan nódulos pulmonares mayores de 4 mm. Han disminuido el engrosamiento septal y las opacidades reticulares pulmonares bibasales visibles en estudio previo. No se observa panal. Superficies pleurales y pericardio sin alteraciones. Corazón de tamaño normal. Grandes vasos mediastínicos de trayecto y calibre normal. No se observan linfonodos mediastínicos mayores de 10 mm. Tejido tímico en mediastino anterior. Esqueleto torácico sin lesiones traumáticas ni infiltrativas evidentes. HALLAZGOS: Examen sin evidencia de diseminación torácica. Disminución de los signos de enfermedad pulmonar intersticial.